Tomografía computada de tórax
Hallazgos: Fracturas de arcos costales posteriores izquierdos, que en control actual se observan cabalgadas desde el 7° hasta el 10º arco (antes la séptima y octava presentaban mínimo cabalgamiento). La 8ª costilla presenta dos rasgos de fractura, con un pequeño fragmento óseo interpuesto. Fractura del 11° arco costal posterior, con mínimo desplazamiento (menor de 2 mm). Leve derrame pleural izquierdo de discreta mayor cuantía, con menor insuflación del campo pulmonar y persistencia de las atelectasias subsegmentarias del lóbulo inferior izquierdo y língula. También se observan finas bandas atelectásicas en lóbulo superior derecho y lóbulo medio. No se aprecia neumotórax. Tráquea y bronquios principales permeables. No se observa condensación ni nódulos sospechosos. Nódulo calcificado apical derecho, benigno. Escasas opacidades centrolobulillares en lóbulos superiores de predominio derecho inespecíficas, posiblemente de origen inflamatorio. Leve derrame pericárdico, de similar cuantía. Grandes vasos mediastínicos de trayecto conservado. Calcificaciones parietales en aorta y vasos supraaórticos. Tronco de la arteria pulmonar de 29 mm. Corazón de tamaño normal. Calcificaciones en el plano valvular aórtico y en vasos coronarios. Linfonodos mediastínicos e hiliares menores de 10 mm, con algunos calcificados. Calcificación en tejido mamario izquierdo.
Impresión diagnóstica: Fracturas de los arcos costales posteriores izquierdos, en control actual cabalgadas desde la 7°a la 10ª costilla. Leve derrame pericárdico, de similar cuantía. Ateromatosis aortocoronaria y vasos supraaórticos.